INFORME DE TC DE TÓRAX

HALLAZGOS:
Artefacto de movimiento e hipoinsuflación. Vía aérea principal permeable. Foco de condensación y atelectasia de los segmentos basales del lóbulo inferior izquierdo, con algunas áreas de realce heterogéneo. También se identifica imagen de condensación y relleno alveolar en segmento basal posterior del lóbulo inferior derecho asociado a leve engrosamiento bronquial. Derrame pleural izquierdo de moderada cuantía con componente intercisural, de densidad no líquida y signos de loculación. Se aprecian algunas burbujas de gas en el espesor del derrame y en regiones anti declive. No se observan engrosamientos pleurales nodulares. Se ha agregado derrame pleural laminar a derecha. No se observan nódulos pulmonares mayores de 5 mm. Grandes vasos mediastínicos de calibre habitual. Ateromatosis cálcica de vasos supraaórticos y aorta, elongados. Adenopatías subcarinal de 12 mm e hiliares derechas de hasta15 mm. Linfonodos de 5 mm en la cadena mamaria interna izquierda. Leve dilatación auricular izquierda. No se observa derrame pericárdico significativo. Tenues calcificaciones en vasos coronarios. Tiroides aumentada de tamaño con nódulos bilaterales de hasta 18 mm y algunas calcificaciones. Puente óseo con articulación rudimentaria entre los arcos posteriores de la 8va y 9a costilla izquierda. No identifico lesiones óseas de aspecto agresivo.

IMPRESIÓN DIAGNÓSTICA:
Imagen de condensación del lóbulo inferior izquierdo asociado a moderado derrame pleural con signos de loculación y algunas burbujas de aire, que pueden estar en contexto de toracocentesis reciente o de origen infeccioso. Foco de condensación en lóbulo inferior derecho. Derrame pleural laminar derecho. Adenopatías subcarinal, hiliares derecha y en cadena mamaria izquierda. Bocio multinodular. Ateromatosis aortocoronaria y de vasos supraaórticos.